INFORME DE TC DE TÓRAX
HALLAZGOS: Árbol traqueo-bronquial principal permeable. Pulmones adecuadamente insuflados, sin imágenes de condensación ni nódulos pulmonares sospechosos. Superficies pleurales y pericardio sin alteraciones. Corazón de tamaño normal. Grandes vasos mediastínicos de trayecto y calibre normales. No se observa linfonodos mediastínicos aumentados de tamaño. Esqueleto torácico sin lesiones traumáticas ni infiltrativas evidentes. Gran defecto diafragmático central e izquierdo, de aproximadamente 14 x 18 cm, con tejido adiposo, estómago, unión gastroesofágica, primera porción del duodeno y parte del colon transverso herniados al tórax, determinando desplazamiento hacia anterior y a la derecha de las estructuras del mediastino. Estómago volvulado en el eje órgano-axial.
IMPRESIÓN: Gran hernia diafragmática, con las características descritas, sin cambios significativos.